Antecedentes: PCR recuperado.
Hallazgos: Tráquea: Se ha instalado un tubo traqueal con extremo a la altura de la carina. Solución de continuidad en la pared posterior de la tráquea compatible con una rotura. Enfisema de las partes blandas alrededor de la tráquea en la región superior. Bronquios permeables. Parénquima: Ha aumentado el vidrio esmerilado y opacidades peribronquiales en el pulmón derecho. Engrosamiento septal basal bilateral. Pleura: Leve derrame izquierdo no tabicado similar al estudio anterior. Atelectasia pasiva del parénquima adyacente. Aorta torácica y arteria pulmonar sin cambios. Vía venosa en vena cava superior. Cardiomegalia. Linfonodos mediastínicos e hiliares: Normales. Estructura ósea. Fracturas costales recientes. Osteoesclerosis. Pared torácica: Sin hallazgos significativos.
Impresión: Rotura traqueal. Opacidades peribronquiales y aumento de atenuación en vidrio esmerilado derechas de aspecto inflamatorio. Signos de edema intersticial. Leve derrame pleural izquierdo. Cardiomegalia y signos de hipertensión pulmonar. Fracturas costales bilaterales.